TC de tórax
Hallazgos: Tráquea y bronquios permeables, de calibre conservado. Parénquima pulmonar sin focos de condensación ni nódulos sospechosos. Opacidad nodular de aspecto triangular en el lóbulo medio, benigna. Superficies pleurales normales, sin derrame. Grandes vasos mediastínicos trayecto y calibre conservado. Corazón de tamaño normal. No se observan linfonodos hiliares o mediastínicos aumentado de tamaño. Linfonodo cervical inferior izquierdo levemente prominente, mide 6 mm. No se observan adenopatías supraclaviculares y/o axilares. No se identifican lesiones óseas.
Impresión diagnóstica: Examen sin hallazgos sugerentes de diseminación de su enfermedad en el tórax.